Tomografía computada de tórax

Hallazgos:
Tráquea y bronquios principales permeables. En el segmento anterior de lóbulo superior derecho se observa un pequeño nódulo de 4 mm (imagen 49) que ha aumentado de tamaño con respecto a primer control del 20/01/2015 Los restantes nódulos pulmonares bilaterales no presentan cambios con respecto a estudios previos. Han aparecido pequeños focos de atenuación en vidrio esmerilado en el lóbulo inferior izquierdo. Densidades lineales de aspecto residual en la base pulmonar izquierda. Corazón de tamaño normal. Grandes vasos mediastínicos de calibre y trayecto conservado. Linfonodos mediastínicos e hiliares de características normales. Esqueleto torácico sin lesiones traumáticas ni infiltrativas evidentes.

Impresión diagnóstica:
Control de CA de colon. Discreto aumento de tamaño de un nódulo pulmonar sólido del segmento anterior de lóbulo superior derecho. Restantes nódulos pulmonares estables en tamaño. Aparición de pequeños focos de atenuación en vidrio esmerilado en el lóbulo inferior izquierdo, posiblemente de naturaleza inflamatoria/ infecciosa.